Tomografía computada de tórax

Hallazgos:
Árbol tráqueo-bronquial principal permeable. Extensa condensación excavada en el lóbulo superior izquierdo que compromete principalmente a segmento anterior y apicoposterior. La región cavitada presenta un nivel hidroaéreo, mide 50 x 50 x 40 mm en sus diámetros anteroposterior, transverso y longitudinal. La condensación contacta ampliamente con la pleura parietal y mediastínica, sin evidencia de extensión hacia estas estructuras. Nódulo de 3 mm en el segmento lateral del lóbulo medio. Derrame pleural bilateral leve asociado a atelectasias pasivas bibasales. Banda parenquimatosa basal derecha. Grandes vasos mediastínicos permeables y de calibre conservado. Tronco de la pulmonar mide 26 mm. Múltiples imágenes densas subsegmentarias hacia el lóbulo inferior derecho, segmentos anteriores del lóbulo superior izquierdo y de la língula, que impresionan como material de embolización. Corazón de tamaño límite normal alto. Linfonodos mediastínicos levemente aumentados de tamaño a izquierda. Cambios degenerativos en la columna lumbar. No se observan lesiones óseas traumáticas ni destructivas. Signos de daño hepático crónico, con signos de hipertensión portal caracterizados por várices esofágicas, trombosadas con material radioopaco, y ascitis. Colelitiasis.

Impresión:
Tromboembolismo pulmonar secundario a material de embolización (lipiodol-histoacryl). Extensa condensación excavada y abscedada del lóbulo superior izquierdo. Leve derrame pleural bilateral.